Informe de TC de tórax
Descripción de hallazgos: Vía aérea principal permeable. No se observan focos de condensación. Enfisema paraseptal bilateral, mayor en los lóbulos superiores. Persisten los signos de enfermedad pulmonar difusa, caracterizados por opacidades reticulares bilaterales asociadas a bronquiectasias y bronquiolectasias por tracción, de predominio periférico y basal, sin panalización como rasgo predominante, y que no han variado significativamente en cuantía ni distribución respecto a estudios previos. No se observa derrame pleural. Tronco de la arteria pulmonar mide 29 mm. Aorta torácica de calibre conservado, con placas de ateroma calcificadas parietales y en troncos supraaórticos. Corazón de tamaño normal. Calcificaciones en arterias coronarias. Linfonodos mediastínicos levemente aumentados de tamaño, sin cambios. Pequeña hernia hiatal por deslizamiento.
Impresión: Enfermedad pulmonar difusa con fibrosis, estable respecto de estudios previos. Ateromatosis cálcica aórtica, de troncos supraaórticos y arterias coronarias.